INFORME DE TC DE TÓRAX
HALLAZGOS: Tráquea y bronquios principales permeables. Bronquiectasias cilíndricas con nódulos calcificados y bandas pleuroparenquimatosas de aspecto secuelar en ambos lóbulos superiores y el segmento superior del lóbulo inferior derecho, sin cambios. Se asocian a zonas de menor atenuación que sugieren compromiso obstructivo de la vía aérea pequeña. No se observan focos de condensación. Persiste una opacidad nodular peribroncovascular no calcificada de 11 mm en el segmento superior del lóbulo inferior derecho (imagen 129), que no presenta cambios en su tamaño ni morfología respecto a estudio previo. No han aparecido otros nódulos. Sin derrame pleural. Grandes vasos mediastínicos de trayecto y calibre habitual. Ateromatosis calcificada aórtica y de vasos supraaórticos. Corazón de tamaño normal, sin derrame pericárdico. Calcificaciones coronarias. No se observan linfonodos mediastínicos aumentados de tamaño. Linfonodos mediastínicos e hiliares izquierdos calcificados. Estructura ósea sin lesiones de aspecto agresivo. Pequeños nódulos hipodensos tiroideos, similares.
IMPRESIÓN DIAGNÓSTICA: Opacidad nodular del lóbulo inferior derecho, sin cambios en tamaño o morfología. Bronquiectasias y bandas de aspecto secuelar pulmonar bilaterales estables. Ateromatosis aortocoronaria y de vasos supraaórticos. Nódulos tiroideos, sin variación.